Hallazgos:
Examen técnicamente limitado por artefacto de movimiento respiratorio y de latido cardiaco. Se logró adecuada opacificación de la arteria pulmonar y sus ramas principales. No se observan defectos de llene en el árbol arterial pulmonar hasta ramas segmentarias que sugieran trombos. Ramas subsegmentarias no evaluables. Tronco de la arteria pulmonar de 24 mm de diámetro. Cámaras cardiacas de tamaño conservado, con relación VD/VI < 1. Calcificaciones coronarias. Grandes vasos mediastínicos sin alteraciones. Escasas calcificaciones aorticas. No se observan linfonodos mediastínicos aumentados de tamaño. Moderado a severo derrame pleural bilateral, con signos de loculación a derecha. Engrosamiento pericardico asociado a moderado a severo derrame pericardico. No se observa signos de sobrecarga ventricular derecha. Árbol traqueo-bronquial principal permeable. Pulmones hipoinsuflados. Atelectasia parcial de ambos pulmones. Numerosos nódulos pulmonares sólidos bilaterales, de distribución al azar, de hasta 9 mm. No se observa imágenes de condensación neumonica.Imagen de contorno convexo en lobulo superior derecho, en segmento apical, paramediastinica, de aproximadamente 4 x 3,2cm. Lesión lítica de aspecto agresivo de la quinta costilla derecha y del 9° cuerpo vertebral torácico.

Impresión:
Examen sin evidencias de tromboembolismo pulmonar de ramas principales y segmentarias. Imagen sugerente de lesión neoplasica en lóbulo superior derecho.Nódulos pulmonares bilaterales, inespecíficos, podrían corresponder a compromiso secundario. Moderado a severo derrame pleural bilateral, tabicado a derecha, con atelectasia parcial de ambos campos pulmonares. Engrosamiento pericardico asociado a moderado a severo derrame. Lesiones sugerentes de compromiso óseo secundario.